Informe de TC de tórax

Hallazgos:
Árbol tráqueo-bronquial principal permeable. Grandes vasos mediastínicos de trayecto y calibre normal. Disminución de volumen del pulmón izquierdo, sin cambios. Imágenes densas lineales parenquimatosas en lóbulo superior izquierdo, compatibles con secuelas de neumonitis actínica, sin variación significativa en comparación a examen previo. Expansor en región mamaria izquierda. Fracturas consolidadas del arco anterior de la 3° y 4° costillas izquierdas, persistiendo discreta alteración del trabeculado óseo, probablemente en el contexto de secuelas actínicas. No se identifican nódulos pulmonares No se observa derrame pleural, ni neumotórax. No se observa linfonodos mediastínicos aumentados de tamaño. Corazón de tamaño normal.

Impresión:
Disminución del volumen pulmonar izquierdo, asociado a secuelas de neumonitis actínica en LSI, sin variación en comparación a examen previo. Fracturas antiguas del 3° y 4 arco anterior costal izquierdos.